Descripción de hallazgos: Árbol tráqueo-bronquial principal permeable. Pulmones bien insuflados, sin imágenes de condensación ni nódulos sólidos mayores de 4 mm. Atelectasias subsegmentarias en ambas bases pulmonares. No se observa derrame pleural. No se observa linfonodos mediastínicos aumentados de tamaño. Corazón de tamaño normal. Grandes vasos mediastínicos de trayecto y calibre normal. Placas ateromatosas aórticas con calcificaciones.
Impresión: Sin signos de recidiva intratoracica de su enfermedad de base Ateromatosis cálcica aórtica.